HALLAZGOS: Colección pseudoaneurismática intra pericárdica, con llene progresivo tras el uso de contraste, de localización adyacente al aspecto anterior de la aorta ascendente y que se extiende caudalmente en situación paracardíaca derecha. Esta la lesión descrita impresiona tener un trayecto de curso anterior y lateral respecto a la aorta ascendente que se comunica hacia el aspecto posterolateral derecho del plano valvular aórtico protésico. Mide aproximadamente 58 x 47 en sus ejes axiales mayores x 102 mm en su extensión cefalocaudal y muestra defecto de llene hacia su aspecto más caudal, hallazgo que puede traducir trombosis parcial o bajo flujo. Asocia leve engrosamiento del pericardio (4 mm) y algunos cambios inflamatorios de los tejido blandos adyacentes. No se observa neumomediastino. Tubo valvulado con reemplazo de aorta ascendente y del cayado aórtico tipo elephant trunk, permeable, sin estenosis significativa. Flap de disección en el segmento proximal de la arteria subclavia izquierda, con ambos lúmenes permeables y flujo hacia distal. Origen de la arteria vertebral izquierda inmediatamente distal al flap de disección, identificando menor realce respecto de la arteria vertebral contralateral, lo cual puede reflejar bajo flujo o posible extensión de la disección, no siendo evidente en este estudio. Restantes troncos vasculares supraaórticos permeables. Origen común de carótida común izquierda y del tronco braquiocefálico. Aorta torácica descendente de calibre y trayecto normales, sin áreas de estenosis ni flaps de disección. Vasos coronarios permeables en sus tercios proximales evaluables, en particular la arteria CD muestra adecuada emergencia y transcurre adyacente a la colección pseudoaneurismática, no identificando áreas de compresión ni estenosis. Persiste dilatación de cavidades ventriculares izquierdas. No se observan trombos intracavitarios. Tráquea y bronquios de calibre normal, permeables. Leve derrame pleural derecho con densidad entre 10- 20 UH. Se asocia atelectasia del segmento basal posterior del lóbulo inferior ipsilateral. Se ha resuelto derrame pleural izquierdo. No se identifican áreas de condensación. No se han agregado adenopatías mediastínicas. Suturas metálicas de esternotomía línea media, con adecuada agrandamiento esternal, no identificando colecciones de la pared anterior del tórax. Resto sin cambios.
IMPRESIÓN: Colección pseudoaneurismática adyacente al aspecto anterior de la aorta ascendente, con imagen sugerente de fuga paravalvular protésica en el aspecto posterolateral derecho. Flap de disección en arteria subclavia izquierda, con imagen sugerente de extensión hacia la arteria vertebral ipsilateral o bajo flujo. Leve derrame pleural derecho. Resto sin cambios.